Tomografía computada de tórax
Descripción de hallazgos: Enfisema centro lobulillar y paraseptal con bulas apicales de hasta 3.5 cm de diámetro. En el segmento apical del lóbulo superior derecho se observa un nódulo de 1.3 cm con calcificaciones principalmente periféricas de aspecto moteado y centro hipodenso con densidades de hasta menos 30 UH. No se observan otros nódulos ni focos de condensación. Opacidades lineales en las regiones posteriores de ambos pulmones que no persisten luego de la posición en prono. Grandes vasos de configuración y calibre normal. Ateromatosis aórtica. Corazón de tamaño conservado. Masa cervical de 6.9 x 5.5 cm dependiente de la glándula tiroides, con extensión a la región superior del mediastino por sobre el nivel de la vena innominada. Esta lesión se extiende también a la región posterior y rechaza la tráquea y el esófago al lado contra lateral. En el lado izquierdo se observan también otras pequeñas formaciones nodulares menos definidas. En los cortes abdominales se observa cálculos renales bilaterales, el mayor de ellos de 6 mm.
Impresión diagnóstica: Enfisema pulmonar. Nódulo pulmonar en el segmento apical del lóbulo superior derecho con características de corresponder a un hamartoma. Masa cervical dependiente de la glándula tiroides con extensión intratorácica.